Hallazgos:
Árbol traqueo bronquial permeable. Nódulo de 3 mm en el segmento apicoposterior del LSI. Dos nódulos de 4 mm en el segmento anterior del LSD. Nodulo de 4 mm en el segmento superior del LID. Nodulo de 3 mm en el segmento basal posterior del LII. Nodulo de 3 mm en el segmento basal lateral del LII. Grandes vasos mediastínicos sin alteraciones, salvo una placa ateromatosa calcificada en el arco aortico. No se observa linfonodos mediastínicos aumentados de tamaño. Cámaras cardiacas de tamaño y configuración normal. Pequeña imagen hipodensa en el segmento 4 del hígado, compatible con cambios posquirúrgicos.